TC de tórax

Hallazgos:
Árbol traqueo-bronquial principal permeable. Persisten algunas bronquiectasias cilíndricas aisladas en el lóbulo inferior izquierdo. No se observa imágenes de condensación ni nódulos sospechosos. Superficies pleurales y pericardio sin alteraciones. Corazón de tamaño normal. Grandes vasos mediastínicos de trayecto y calibre normales. Ateromatosis cálcica aórtica en arco y porción descendente y en vasos supraaórticos. Ha disminuido de tamaño la adenopatía paratraqueal inferior izquierda, actualmente mide 9 mm (en estudios previos medía 11 mm). Resto de linfonodos sin variaciones significativas de tamaño. Esqueleto torácico sin lesiones traumáticas ni infiltrativas evidentes. Imagen ovalada de estirpe lipomatosa en cabeza humeral derecha, evidenciada en estudios previos. Reservorio de quimioterapia en región pectoral derecha, derecha con extremo distal en vena cava superior.

Impresión diagnóstica:
Leve disminución de tamaño de la adenopatía paratraqueal inferior izquierda. Resto de examen sin variaciones significativas.